TC DE TÓRAX
HALLAZGOS: Árbol traqueo-bronquial principal permeable. Pulmones adecuadamente insuflados, sin imágenes de condensación ni nódulos. Superficies pleurales y pericardio sin alteraciones. Corazón de tamaño normal. La pared del VD se ubica a 18 mm del cuerpo esternal. Stent en arteria circunfleja. Grandes vasos mediastínicos de trayecto y calibre normal. Ateromatosis cálcica coronaria y aortica. Las calcificaciones aórticas se distribuyen principalmente en el cayado y aorta descendente. En la aorta ascendente no se observan placas de calcio No se observan linfonodos mediastínicos aumentados de tamaño. No se observan lesiones óseas infiltrativas ni destructivas. Cambios degenerativos en columna dorsal.
IMPRESIÓN: Ateromatosis aortocoronaria. Stent en arteria circunfleja.